Hallazgos: Adecuada opacificación de arteria pulmonar y sus ramas, no identificando imagen endoluminal compatible con trombo en la rama para el segmento anterior del lóbulo superior izquierdo. Aumento del calibre de la arteria pulmonar la que mide a nivel del tronco pulmonar 39 mm. La relación ventrículo derecho ventrículo izquierdo es mayor a uno. Árbol tráqueo-bronquial principal permeable. Pulmones moderadamente insuflados. Imágenes cistoideas con patrón de panalización, de predominio periférico y hacia ambas bases pulmonares. Foco de condensación de aspecto nodular e irregular, vascularizado en el lóbulo superior derecho. No se observa derrame pleural ni pericardico. Múltiples linfonodos hiliares derecho y mediastínicos pretraqueales, precarinales y prevasculares de hasta 40 mm..
Impresión diagnóstica: Signos de neumopatía intersticial con patrón tipo UIP Masa de aspecto neoplásico en el vértice pulmonar derecho asociado a adenopatías hiliares derechas Pequeño trombo en la arteria para el segmento anterior del lóbulo superior izquierdo Signos de hipertensión pulmonar